INFORME DE TC DE TÓRAX
HALLAZGOS: Árbol traqueo-bronquial principal permeable. Pequeños nódulos menores de 4 mm calcificados bilaterales de aspecto granulomatoso. Tenue retículo en las regiones subpleurales de lóbulos inferiores con bronquiectasias por tracción. No se observa panalización, focos de condensación o aumento atenuación en vidrio esmerilado. Bandas atelectásicas subsegmentarias bibasales. Superficies pleurales y pericardio sin alteraciones. Corazón de tamaño normal. Aneurisma del septo interauricular. Grandes vasos mediastínicos de trayecto y calibre normales. Calcificaciones parietales en arco aórtico No se observan linfonodos mediastínicos aumentados de tamaño. Nódulos mamarios bilaterales calcificados Esqueleto torácico con cambios degenerativos. Sin lesiones traumáticas ni infiltrativas evidentes.
IMPRESIÓN: Signos de leve fibrosis basal que puede ser residual o corresponder a una enfermedad intersticial inicial. Ateromatosis aórtica